Descripción de hallazgos:
Árbol traqueo-bronquial principal permeable. No observo imágenes de condensación ni nódulos sospechosos. Tampoco hay presencia de derrame pleural ni pericárdico. Corazón de tamaño normal. Grandes vasos mediastínicos de trayecto y calibre normales. El tronco de la arteria pulmonar mide 24 mm. No se observan linfonodos mediastínicos aumentados de tamaño. Esqueleto torácico sin lesiones destructivas. Secuelas de fracturas costales anteriores derechas. Hallazgos: Examen sin evidencia de diseminación torácica de primario conocido.